Tomografía computada de tórax
Hallazgos: Examen con adecuado contraste a nivel de arteria pulmonar y ramas segmentarias. No se observan defectos de llene sugerentes de trombos agudos, solol un defecto lineal no oclusivo de rama segmentaria en LII, consistente con material organizado residual al comparar con estudio de mayo 2014. Arteria pulmonar a nivel de la bifurcación de calibre normal. Cámaras cardiacas de tamaño normal, sin desviación de septo y con relación VD/VI menor a 1. Árbol tráqueo-bronquial principal permeable. Grandes vasos mediastínicos de trayecto y calibre normal. Campos pulmonares sin imágenes de condensación ni nódulos. No se observa derrame pleural. No se observa linfonodos mediastínicos aumentados de tamaño.
Impresión: Examen negativo para tromboembolismo pulmonar agudo, escaso material organizado intravascular secuelar de episodio previo.